Informe de TC de tórax

Descripción de hallazgos:
Vía aérea principal permeable. No se observa focos de condensación. Persiste opacidad focal alargada en vidrio esmerilado en el segmento basal posterior del lóbulo inferior derecho paravertebral, con mínima dilatación bronquial, sin cambios significativos. Nódulo sólido de 6 mm en el segmento basal lateral del lóbulo inferior izquierdo, sin cambios significativos. No han aparecido otros nódulos. Superficie pleural lisa, sin derrame. Grandes vasos mediastínicos de calibre normal. Escasas calcificaciones parietales aórticas. Corazón de tamaño normal. No se observa derrame pericárdico. Linfonodos mediastínicos de tamaño normal. Esqueleto torácico sin lesiones infiltrativas. Nefrolitiasis bilateral no obstructiva.

Impresión:
Opacidad focal del lóbulo inferior derecho y nódulo pulmonar del lóbulo inferior izquierdo, estables.